Informe de TC de tórax
Hallazgos: Se logra adecuado contraste a nivel de arteria pulmonar y ramas segmentarias. No se observan defectos de llene sugerentes de trombos. Arteria pulmonar a nivel de la bifurcación de calibre normal, mide 27 mm. Cámaras cardiacas de tamaño aumentado, sin desviación de septo y con relación VD/VI menor a 1. No hay derrame pleural. Ateromatosis coronaria. Tubo endotraqueal con extremo distal a 2 mm de la carina. No se observan tapones mucosos endobronquiales. Atelectasia subsegmentaria en el LSD. No se observa otras condensaciones ni nódulos. Derrame pleural laminar a derecha. Aorta torácica de calibre y trayecto conservada. Ateromatosis cálcica gruesa en su cayado y en vasos supraaórticos. No se observa linfonodos mediastínicos aumentados de tamaño.
Impresión: Examen negativo para tromboembolismo pulmonar ni disección aórtica. Tubo endotraqueal en posición baja. Atelectasia subsegmentaria del LSD. Ateromatosis aorto - coronaria. Aumento de tamaño de cavidades cardiacas